Descripción de hallazgos:
Tráquea y bronquios fuentes permeables. Ambos pulmones presentan extensas zonas de vidrio esmerilado y retículo, con discreto predominio superior en el eje craneo caudal y sin predominio en el plano axial. Se asocia a escasas bronquiolectasias por tracción y patrón de atenuación en mosaico con atrapamiento aéreo. No se observan linfonodos mediastínicos mayores de 10 mm. Corazón de tamaño normal. Aorta de trayecto y calibre normal. Presenta ateromatosis calcificada en el cayado aórtico. Tronco de la arteria pulmonar levemente dilatada, mide 34 mm. No se observan derrame pericárdico ni pleural. Esqueleto torácico sin lesiones destructivas. Leve espondilosis columna dorsal. Pequeña hernia hiatal. Hígado y bazo con densidad dentro de rangos normales.

Impresión diagnóstica:
Enfermedad pulmonar difusa no- UIP, los hallazgos son altamente sugerentes de neumonía por hipersensibilidad. Leve dilatación del tronco de la arteria pulmonar.